Informe de TC de tórax
Hallazgos: Árbol traqueo-bronquial principal permeable. Campos pulmonares sin imágenes de condensación ni nódulos sospechosos. Superficies pleurales y pericardio sin alteraciones. No se observa derrame pleural. Corazón de tamaño normal. Grandes vasos mediastínicos de trayecto y calibre normales. Tenues placas de ateroma calcificadas del arco aórtico. No se observan linfonodos mediastínicos aumentados de tamaño. Esqueleto torácico sin lesiones traumáticas ni infiltrativas evidentes.
Impresión: Examen sin evidencias de diseminación torácica. Tenue Ateromatosis cálcica aortica.